Hallazgos:
Se obtiene adecuado opacificación a nivel de arteria pulmonar. No se identifican defectos de llene intraluminales sugerentes de trombos en arteria pulmonar ni en sus ramas. El diámetro de la arteria pulmonar es de calibre normal, mide 29 mm. La relación entre el diámetro del ventrículo derecho y el diámetro del ventrículo izquierdo es menor a 1, tampoco se ve desviación del tabique interventricular hacia la izquierda. Aorta de trayecto y calibre normales. Placas ateromatosas calcificadas en arco aórtico y arterias coronarias. Cavidades cardíacas de características habituales. Tráquea y bronquios principales permeables. Tubo endotraqueal a 5 mm de la carina. Condensaciones bibasales y segmentos superiores de ambos lóbulos inferiores asociado a opacidades en vidrio esmerilado y nódulos centrolobulillares con configuración en árbol en brote. Placas pleurales calcificadas bilaterales y en ambas superficies diafragmáticas. No observo linfonodos mediastinicos aumentados de tamaño. Sonda enteral en esofago.

Impresión:
Examen negativo para TEP. Condensaciones bibasales, asociado a arbol en brote sugerente de un proceso infeccioso. Enfermedad pleural relacionada al asbesto. Ateromatosis cálcica de aorta y arterias coronarias.